INFORME DE TC DE TÓRAX
HALLAZGOS: Árbol tráqueo-bronquial principal permeable. Respecto a control previo ya no es visible tapón mucoso del bronquio basal posterior del LID. Focos de condensación con broncograma aéreo con compromiso casi completo de ambos lóbulos inferiores. Atelectasia subsegmentaria lingular, sin variación. Derrame pleural bilateral más acentuado a izquierda, sin tabiques ni realce pleural, ha aumentado respecto a control previo. No se observa neumotórax. No se observa linfonodos mediastínicos aumentados de tamaño. Grandes vasos mediastínicos de trayecto y calibre normal. Placas de ateroma parietales aórticas con calcificaciones. Corazón de tamaño normal, sin derrame pericárdico. Catéter venoso central yugular derecho con extremo en vena cava superior.
IMPRESIÓN DIAGNÓSTICA: Repermeabilizacion de bronquios segmentarios del LID. Condensación y atelectasia casi total de ambos lóbulos inferiores, estables. Derrame pleural bilateral más acentuado a izquierda, de mayor cuantía que en examen previo. Ateromatosis aórtica.